Tomografía computada de tórax
Hallazgos: Masa pulmonar en el lóbulo superior derecho , de contorno irregular y espiculado, comprometiendo segmento anterior y apical. Mide aproximadamente 62 mm en el eje mayor, contactando ampliamente con la pared torácica apical anterior y borde mediastínico adyacente a la vena cava superior. No se observa signos categóricos de invasión del mediastino ni de la pared torácica. Amputa bronquios subsegmentarios, con atelectasia y broncograma mucoso hacia distal. En su espesor se observa algunas calcificaciones distróficas. No se observa nódulos sospechosos en el resto de los campos pulmonares. En la vía aérea se observa engrosamientos focales difusos calcificados que comprometen desde tráquea hasta bronquios subsegmentarios. En la tráquea se observa respeto de la pared membranosa posterior. Linfonodos hiliares derechos de hasta 9 mm en el eje menor. Linfonodos mediastínicos paratraqueales derechos de hasta 8 mm en el eje menor. No se observa enfisema pulmonar. No se observa derrame pleural. Aorta y arteria pulmonar de calibre normal. Calcificaciones parietales aorticas. No se observa nódulos en las glándulas SSRR.
Impresión: Masa pulmonar del LSD, de aspecto neoplásico. Enfermedad difusa de la vía aérea, cuyas características son sugerentes de una traqueopatía osteocondroplástica.